Tomografía computada de tórax

Descripción de hallazgos:
Árbol tráqueo-bronquial principal permeable. Grandes vasos mediastínicos de trayecto y calibre normal. Pulmones bien insuflados, con imagen de engrosamiento del intersticio intralobulillar de predominio basal y periférico, con algunas imágenes en vidrio esmerilado en las bases y respeto subpleural en algunas zonas. Pequeña imagen quística de localización subpleural, de 10 mm de diámetro, en el segmento superior del lóbulo inferior derecho. Pequeño nódulo calcificado de 4 mm de diámetro en el segmento basal posterior del lóbulo inferior derecho. No se observa derrame pleural. Se observan algunos linfonodos mediastínicos paraaórticos y paratraqueales bajos, con diámetro de hasta 7 mm. en el eje menor. Corazón de tamaño normal. No se observan lesiones del esqueleto torácico.

Impresión diagnóstica:
Engrosamiento intersticial pulmonar bilateral de predominio basal y periférico con patrón compatible con NSIP. Pequeño nódulo pulmonar de aspecto benigno (calcificado).